Tomografía computada de tórax
Antecedentes: Leucemia. Neumonía tratada. Neutropenia febril.
Descripción de hallazgos: Tráquea y bronquios permeables. Persiste el patrón reticular descrito en estudios anteriores. Ha regresado las opacidad de relleno alveolar en la base del hemitórax izquierdo, actualmente se observa el patrón reticular y leve vidrio esmerilado a este nivel. En la región posterior del pulmón derecho adyacente a la cisura mayor persiste un foco de condensación de similar tamaño. No han aparecido otros focos. No se observa derrame pleural. Corazón y grandes vasos sin cambios. No se observan adenopatías mediastínicas o hiliares.
Impresión diagnóstica: Regresión de los focos de relleno alveolar basal izquierdo. Persistencia de un foco de condensación posterior en el hemitórax derecho. Resto del estudio sin variaciones.